Hallazgos: Árbol traqueo-bronquial principal permeable. No se observa focos de condensación. Nódulo sólido de 5 mm en segmento lateral del lóbulo medio (imagen 138). Nódulo sólido de 7 mm en segmento superior del lóbulo inferior derecho (imagen 143). Nódulo sólido 9 mm en el segmento superior del lóbulo inferior izquierdo (imagen 111). Múltiples granulomas calcificados en el pulmón izquierdo. Extenso enfisema centrolobulillar bilateral con predominio en los lóbulos superiores. Avanzado enfisema destructivo bilateral en lóbulos inferiores de predominio posterior, mayor en el lóbulo inferior izquierda, asociado a leve reticulado periférico. Superficie pleural y pericardio sin alteraciones. Corazón de tamaño normal. Ateromatosis coronaria. Grandes vasos mediastínicos de trayecto y calibre normal. Ateromatosis calcificada aórtica y de los vasos supraaórticos. No se observan linfonodos mediastinicos mayores de 10 mm. En el esqueleto torácico no se observan lesiones traumáticas ni destructivas. Cambio degenerativo dorsolumbares.
Impresión diagnóstica: Avanzado enfisema destructivo bilateral de ambos lóbulos inferiores. Moderado enfisema centrolobulillar en lóbulos superiores. Nódulos sólidos, el mayor de ellos de 9 mm. Se sugiere controlar en 3 a 6 meses. Ateromatosis aórtica y coronaria.